DESCRIPCIÓN DE HALLAZGOS: Tráquea y bronquios principales permeables. En el lóbulo medio se observan numerosos nódulos centrolobulillares, la mayoría de ellos, con morfología de árbol en brote que comprometen tanto el segmento medial como lateral. Las paredes bronquiales se observan levemente engrosadas y en la región inferior del segmento medial se visualiza un pequeño foco de condensación. Estos pequeños nódulos centrolobulillares descritos también se observan en ambos lóbulos inferiores a la altura del lóbulo medio y algunos también en la língula, de ubicación preferentemente periférica. Superficies pleurales normales. Grandes vasos de configuración y calibre conservado. Ateromatosis aórtica. Corazón de tamaño normal. No se observa linfonodos hiliares o mediastínicos aumentados de tamaño. Glándulas suprarrenales normales.
IMPRESIÓN: Las alteraciones visibles en el parénquima pulmonar son compatibles con una bronquiolitis infecciosa. En el diagnóstico etiológico se sugiere considerar la posibilidad de un micobacterium avium entre otras causas. Se recomienda controlar.